Informe de TC de tórax

Hallazgos:
Examen técnicamente adecuado, con buena opacificación de la arteria pulmonar y sus ramas. Se observan defectos de llene central en las ramas segmentarias y subsegmentarias de la arteria pulmonar en lóbulo inferior derecho, lóbulo superior izquierdo, língula y lóbulo inferior izquierdo, que determinan dilatación vascular, compatibles con tromboembolismo pulmonar. Tronco de la arteria pulmonar de 27 mm de diámetro. Cámaras cardiacas de tamaño conservado, con relación VD/VI < 1. Grandes vasos mediastínicos sin alteraciones. No se observan linfonodos mediastínicos aumentados de tamaño. Superficies pleurales y pericardio sin alteraciones. Árbol traqueo-bronquial principal permeable. Pulmones adecuadamente insuflados, escaso enfisema centrolobulillar bilateral. Se observa un nódulo poligonal en el segmento basal anterior del lóbulo inferior derecho y otro en segmento basal posterior del lóbulo inferior izquierdo, sugerente de linfonodos. Esqueleto torácico sin lesiones traumáticas ni infiltrativas evidentes.

Impresión diagnóstica:
Tromboembolismo pulmonar en las ramas segmentarias y subsegmentarias del lóbulo inferior derecho, lóbulo superior izquierdo, língula y lóbulo inferior izquierdo. Escaso enfisema centrolobulillar bilateral.